Informe de TC de tórax

Antecedentes:
Melanoma.

Hallazgos:
Vía aérea central permeable. Parénquima pulmonar de volumen y arquitectura normal, presentando cicatriz retráctil en el lóbulo superior derecho. Pequeñas imágenes de impactación mucosa bronquial. Nódulos de 2 y 3 mm en lóbulo inferior derecho (imagen 250, 318). Superficies pleurales, pericardio sin alteración. Corazón y grandes vasos mediastino de calibre y trayecto normal. No se demostró linfonodos mediastínicos aumentados de tamaño. No hay lesiones óseas destructivas en el esqueleto torácico.

Impresión:
Pequeño nódulo pulmonar de naturaleza indeterminada.